Tomografía computada de tórax
Descripción de hallazgos: Árbol traqueo bronquial principal permeable. Pulmones adecuadamente insuflados. Atelectasia subsegmentarias en língula y lóbulo medio. No se observan focos de condensación. Pequeños nódulos subpleurales de hasta 3 mm en el segmento basal, antero medial del lóbulo inferior izquierdo y otro en el segmento basal posterior del mismo lóbulo. Superficies pleurales y pericardio sin alteraciones. Corazón de tamaño conservado. Grandes vasos mediastínicos de trayecto conservado. Leve ateromatosis cálcica aórtica. Aumento de calibre de arteria pulmonar, mide 32 mm a nivel de su tronco. Reservorio de quimioterapia en hemitórax izquierdo, con catéter venoso subclavio con extremo distal en tronco venoso braquio cefálico izquierdo. Linfonodos mediastínicos de tamaño conservado. Esqueleto torácico sin lesiones traumáticas ni sustitutivas. Aumento de tamaño tiroideo.
Impresión: Nódulos pulmonares de naturaleza indeterminada. Leve ateromatosis aórtica. Bocio tiroideo. Aumento de calibre del tronco de la arteria pulmonar.